TC DE TÓRAX
HALLAZGOS: Árbol tráqueo bronquial principal permeable. No se identifican focos de condensación ni nódulos en el parénquima pulmonar. Pequeña cicatriz parenquimatosa en el lóbulo superior derecho. Corazón de tamaño normal. Vasos supraaórticos en segmentos evaluables y grandes vasos mediastínicos de trayecto y calibre conservado. El tronco de la arteria pulmonar mide 26 mm y la raíz de la aorta mide 27 mm. La aorta torácica descendente mide 22 mm. No se observan linfonodos aumentados de tamaño. No se observan lesiones óseas traumáticas ni destructivas en esta adquisición.
IMPRESIÓN: Examen sin hallazgos de significativos.